Hallazgos: Árbol traqueobronquial principal permeable. No se observa foco de condensación ni nódulos sospechosos. No se observa derrame pleural ni pericárdico. Corazón de tamaño normal. Grandes vasos mediastínicos de calibre conservado. No se observan linfonodos mediastínicos mayores de 10 mm. En el esqueleto torácico no se observan lesiones óseas destructivas. Pequeño foco esclerótico en cuerpo vertebral T7, de 3 mm y 909 UH, sugerente de foco de enostosis Pequeñas imágenes quísticas en lóbulo hepático derecho de hasta 6 mm. Pequeña imagen nodular con realce similar al pool vascular, ubicada en el segmento IV, de 7 mm, probablemente corresponda a un hemangioma. En particular no se identifican alteraciones en la región cervical visible.
Impresión: TC de tórax sin hallazgos patológicos. Quistes y lesión focal hepática hipercaptante, que probablemente corresponda a un hemangioma.